INFORME DE TC DE TÓRAX

HALLAZGOS:
Vía aérea principal permeable. Engrosamiento de las paredes bronquiales. No se observa focos de condensación. Enfisema pulmonar leve predominio paraseptal. Algunas opacidades en banda pulmonares periféricas bilaterales. No se identifica nódulos pulmonares sospechosos. Derrame pleural derecho moderado, que determina atelectasia parcial del lóbulo inferior. Leve derrame pleural izquierdo. Trombosis de aspecto antiguo de la vena yugular interna derecha y de la vena cava superior proximal. La vena cava superior se encuentra permeable desde el cayado la vena ácigos hacia caudal, es pequeña. Desarrollo de circulación colateral en la pared torácica derecha, las que desembocan en la vena cava inferior. Aumento de calibre de la aorta ascendente hasta 42 mm. Placas de ateroma parcialmente calcificadas aórticas y en troncos supraaórticos. Corazón de tamaño normal. No se observa adenopatías mediastínicas. Algunos linfonodos mediastínicos calcificados, así como en el hilio derecho. Aumento de tamaño de la glándula tiroides, con múltiples nódulos hipodensos bilaterales, que se extienden hasta el mediastino superior. Leve aumento de densidad del tejido adiposo subcutáneo de la pared torácica y del mediastino compatible con edema. Secuela de fractura del tercer arco costal anterior derecho y de arcos costales posteriores izquierdos. Acuñamientos leves de cuerpos vertebrales dorsales medios e inferiores y alteración difusa de la densidad ósea compatible con enfermedad renal crónica. Llama la atención hipervascularización de la mucosa del esófago proximal, que puede ser de origen inflamatorio.

IMPRESIÓN:
Derrame pleural derecho moderado y leve izquierdo. Trombosis crónica de vena yugular interna izquierda y vena cava superior. Bocio nodular endotorácico. Dilatación de aorta ascendente. Ateromatosis aórtica. Enfisema pulmonar.